Hallazgos:
Examen técnicamente adecuado. No se observan defectos de llene en el árbol pulmonar compatibles con trombos. Tronco de la arteria pulmonar de 27 mm de diámetro. Cámaras cardiacas de tamaño conservado con relación VD/VI menor a 1. Árbol traqueobronquial principal permeable. Grandes vasos mediastínicos de trayecto normal. Parénquima pulmonar sin imágenes de condensación ni nódulos. No se observa derrame pleural ni neumotórax. No se observa linfonodos mediastínicos aumentados de tamaño.

Impresión:
Examen negativo para tromboembolismo pulmonar.